TC DE TÓRAX

DESCRIPCIÓN DE HALLAZGOS:
Árbol traqueo-bronquial principal permeable. Pulmones hipoinsuflados. Engrosamiento de las paredes bronquiales bilateral y engrosamiento septal de predominio en lóbulos superiores compatible con edema pulmonar. Opacidades en vidrio esmerilado con algunos nódulos centrolobulillares de predominio en lóbulo superior. No se evidencian focos de condensación. Moderado derrame pleural bilateral con atelectasia pasiva parcial de los lóbulos inferiores. Corazón de tamaño límite normal alto. No se identifica derrame pericárdico. Grandes vasos mediastínicos son de trayecto y calibre conservados. Tronco de la arteria pulmonar de 28 mm. Placas de ateroma calcificadas aórtica, origen de arteria subclavia izquierda y coronarias. Linfonodos aumentados de tamaño de hasta 12 mm aortopulmonares y paratraqueales izquierdos inferiores. Esqueleto torácico sin lesiones destructivas. Suturas metalicas de esternotomía indemnes. Marcapaso bicameral, con electrodos en aurícula y ventrículo derechos. Quistes hepáticos de hasta 37 mm y renales bilaterales de hasta 65 mm.

IMPRESIÓN DIAGNÓSTICA:
Opacidad en vidrio esmerilado del lóbulo superior izquierdo asociado a nódulos centrolobulillares que pudieran estar en contexto de cuadro inflamatori-infeccioso. Engrosamiento del intersticio axial y periférico de predominio en lóbulos superiores compatible con edema pulmonar. Derrame pleural bilateral, mayor a derecha, asociado a atelectasia pasiva parcial de los lóbulos inferiores. Linfonodos mediastínicos aumentados de tamaño , inespecificos Lesiones focales hepáticas y renal izquierda de aspecto quístico.